TC de tórax

Descripción de hallazgos:
Árbol traqueo-bronquial principal permeable. Pulmones adecuadamente insuflados, sin imágenes de condensación ni nódulos sospechosos. Quiste aéreo de 15 mm en el segmento superior del LID, otro de 7 mm en el LII. Superficies pleurales y pericardio sin alteraciones. Corazón de tamaño normal. Grandes vasos mediastínicos de trayecto y calibre normales. Ateromatosis del arco aórtico y aorta descendente. No se observan linfonodos mediastínicos aumentados de tamaño. No se observan lesiones óseas de aspecto agresivo.

Impresión:
Pequeños quistes aéreos, en ambos lóbulos inferiores. Ateromatosis aórtica.